TC de tórax

Descripción de hallazgos:
Árbol traqueo-bronquial principal permeable. Pulmones adecuadamente insuflados, con múltiples focos en vidrio esmerilado de predominio periféricos, en todos los lóbulos, asociado a áreas de engrosamiento septal "en empedrado", de predominio en lóbulos superiores. Focos de condensación en áreas dependientes subpleurales bilaterales, mayores a derecha, con algunos signos de organización. Superficies pleurales y pericardio sin alteraciones. Corazón de tamaño normal. Grandes vasos mediastínicos de trayecto y calibre normales. Adenopatías paratraqueales inferiores derechas, subcarinales, hiliares izquierdas y paraesofágicas de hasta 10 mm, algunas de ellas con calcificaciones. Hemangioma en el cuerpo vertebral de T10.

Impresión diagnóstica:
Presencia de áreas en vidrio esmerilado, periféricas y bilaterales, asociadas a focos de consolidación y engrosamiento septal. Hallazgos altamente sugerentes de neumonía COVID 19. Adenopatías mediastínicas e hiliares.